Informe de TC de tórax
Hallazgos: Árbol traqueo bronquial principal permeable. Persiste nódulo sólido de 6 mm en el segmento posterior del lóbulo superior derecho, sin cambios. No se observan imágenes de condensación ni otros nódulos. No se observa derrame pleural ni pericardio. Corazón de tamaño normal. Grades vasos mediastínicos de trayecto y calibre normales. No se observan linfonodos mediastínicos aumentados de tamaño. Esqueleto torácico sin lesiones.
Impresión diagnóstica: Nódulo pulmonar sólido en el segmento posterior del lóbulo superior derecho, de naturaleza indetermina, sin cambios.